TC de tórax

Hallazgos:
Vía aérea central permeable. Dilatación bronquial aislada en lóbulo inferior izquierdo sin cambios. No se observan focos de condensación ni nódulos sospechosos. Superficies pleurales y pericardio sin alteraciones. Corazón de tamaño normal. Calcificaciones en plano valvular mitral sin cambios. Grandes vasos mediastínicos de trayecto calibre conservado. Leve ateromatosis cálcica del arco aórtico y de la arteria subclavia izquierda. No se observan linfonodos mediastínicos ni axilares aumentados de tamaño. Tiroides aumentada de tamaño a expensas de nódulos de hasta 38 mm a izquierda, sin cambios significativos. Esqueleto torácico sin evidencia de lesiones de aspecto agresivo.

Impresión:
Sin evidencia diseminación torácica. Resto del estudio sin cambios significativos consignar.